Descripción de hallazgos:
Examen técnicamente adecuado, con una con pacificación del tronco pulmonar y sus ramas. No se observan defectos de lleno sugerentes de trombos. Corazón de tamaño normal, con adecuada relación VD/VI. El tronco de la arteria pulmonar mide 24 mm. No se observa derrame pericárdico. Cambios postquirúrgicos de cirugía revascularización miocárdica. Alambres de cerclaje esternal, continuos. Grandes vasos mediastínicos de trayecto calibre normal. Ateromatosis aórtica de troncos supraaórticos. No se observan adenopatías mediastínicas, hiliares ni axilares. Reservorio de quimioterapia espesor de celular subcutáneo en la región supraclavicular derecha, con extremo distal en vena cava superior. Superficies pleurales sin alteraciones. Tenue tenue retículo subpleural periférico de predominio en bases pulmonares. No se observa focos de condensación ni nódulos sospechosos. No se observa lesiones óseas destructivas. Porciones evaluables del abdomen destaca disminución de la densidad hepática forma difusa.

Impresión:
Examen sin evidencia de tromboembolismo pulmonar. Tenue retículo subpleural de predominio basal, inespecífico. Ateromatosis aortocoronaria y de troncos supraaórticos. Esteatosis hepática difusa.